TOMOGRAFÍA COMPUTADA DE TÓRAX
HALLAZGOS: Arbol traqueobronquial principal permeable. No se evidencia focos de condensación pulmonar. Persiste nódulo de 5 mm en el segmento superior del lóbulo inferior derecho, sin cambios en relación a examen previo. En el segmento lingular inferior se observa un nódulo adosado de 7,5 mm, de contornos poligonales visible en estudio previo con características de nódulo benigno. Ha desaparecido el compromiso intersticial y áreas de vidrio esmerilado visibles en estudio previo. Pequeños quistes aéreos en el segmento basal ántero-medial del lóbulo inferior izquierdo, sin cambios. No se observa derrame pleural ni neumotórax. Grandes vasos mediastínicos de calibre y trayecto conservado. Arteria pulmonar de calibre límite de 2,9 mm de diámetro. Se observan algunas placas de ateroma calcificadas a nivel de la aorta y arterias coronarias. No se evidencian linfonodos mediastínicos ni hiliares aumentados de tamaño. Corazón de tamaño normal.
IMPRESIÓN DIAGNÓSTICA: Control de neumonía por citomegalovirus con signos de resolución completa. Nódulo de aspecto indeterminado en el lóbulo inferior derecho. Ateromatosis cálcica aórtica y arterias coronarias. Tronco de la arteria pulmonar en valor límite, lo que pudiera reflejar algún grado de hipertensión pulmonar.